Informe de TC de tórax
Hallazgos: Árbol tráqueo-bronquial principal permeable. Grandes vasos mediastínicos de trayecto y calibre normal, permaneciendo imagen hipodensa sugerente de trombo en tronco venoso braquiocefálico derecho Endoprotesis esofágica permeable con sonda enteral intraluminal. Se observa extravasación del medio de contraste a colección pleural. El tubo de drenaje derecho ha migrado y se encuentra fuera de la colección, la que ha aumentado de tamaño (principalmente su componente aéreo)con respecto al estudio previo. Mide actualmente 9.9 x 5.8 x 4.3 en sus ejes anteroposterior, transversal y longitudinal respectivamente. Ha disminuido el derrame pleural derecho, que actualmente es laminar.. No se observa linfonodos mediastínicos aumentados de tamaño. Corazón de tamaño normal.
Impresión diagnóstica: Disfuncion endoprotesis esofagica. Aumento de la colección hidroaérea en lóbulo superior derecho. Trombo no oclusivo en tronco venoso braquiocefálico derecho con extensión a vena cava superior. Derrame pleural derecho laminar.